Informe de TC de tórax

Hallazgos:
Tráquea y bronquios principales permeables. Dilatación del tronco de la arteria pulmonar ( 37 mm) y de ramas intrapulmonares. Leve calcificación en el plano valvular aórtico. Calcificaciones en arterias coronarias. Aorta de trayecto tortuoso. Dilatación de aorta ascendente (41 mm). Calcificación aórtica leve. Cardiomegalia a expensas de marcada dilatación del VI. No se observan nódulos pulmonares. No se observan adenopatías mediastínicas. Adenopatía hiliar izquierda de 9 mm en el eje menor. Superficie pleural sin alteraciones. Escoliosis dorsal dextro convexa y acentuación de la cifosis dorsal. Acentuada osteopenia.

Impresión diagnóstica:
Sin evidencia de diseminación intratorácica de su enfermedad de base. Signos de hipertensión pulmonar. Ateromatosis aórtica y coronaria leve. Esclerosis calcificada leve de la válvula aórtica. Dilatación del VI.